TC de tórax
Hallazgos: Atelectasia cicatricial parcial del LSD que compromete los segmentos apical y posterior, con bronquiectasias cilíndricas y quísticas en su espesor. Bronquiectasias en el LM y en menor cuantía el lóbulos inferiores. Impactación mucosa de la vía aérea distal en el LM. Escasos focos de ocupación del espacio aéreo periféricos. Opacidades en vidrio esmerilado de predominio peribronquial en el segmento basal lateral y posterior del LID. Signos de enfermedad intersticial caracterizado por opacidades lineales, bronquiectasias por tracción y panalización de predominio en la mitad inferior de ambos pulmones, mayor hacia los senos costofrénicos. No se observa atrapamiento aéreo. Superficies pleurales normales, sin derrame. Grandes vasos del mediastino de trayecto y calibre conservado. Placas de ateroma en la pared aórtica. El tronco arterial pulmonar es de calibre normal, mide 24 mm. Corazón de tamaño normal. Leve desviación del mediastino a derecha, particularmente en la región superior. No se observan linfonodos hiliares o mediastínicos aumentados de tamaño. No se observan lesiones óseas.
Impresión diagnóstica: Secuelas de TBC. Atelectasia cicatricial parcial del LSD. Bronquiectasias bilaterales mayores a derecha. Signos de enfermedad pulmonar intersticial fibrosa asociada a colagenopatía. Leves cambios inflamatorios peribronquiales en el LID. Aterosclerosis aórtica.